Informe de TC de tórax
Hallazgos: Vía aérea principal permeable. No se observa focos de condensación ni nódulos pulmonares sospechosos. Superficie pleural lisa, sin derrame. Grandes vasos mediastínicos permeables y de calibre normal. Corazón de tamaño normal, sin derrame pericárdico. No se observa adenopatías mediastínicas ni hiliares. Adenopatías axilares y retropectorales izquierdas agrupadas, la de mayor tamaño de 26 mm. En la región axilar izquierda hay algunos linfonodos redondeados, ninguno mayor de 10 mm. Esqueleto torácico sin lesiones infiltrativas.
Impresión: Adenopatías axilares izquierdas.